Hallazgos: Árbol traqueo-bronquial principal permeable. Pulmones adecuadamente insuflados, sin imágenes de condensación. Nódulos pulmonares bilaterales (al menos 11), el mayor de 5 mm en el segmento ápico posterior del lóbulo superior izquierdo. Superficies pleurales y pericardio sin alteraciones. Corazón de tamaño normal. Grandes vasos mediastínicos de trayecto y calibre normales. No se observan linfonodos mediastínicos aumentados de tamaño. Esqueleto torácico sin lesiones traumáticas ni infiltrativas evidentes. Aumento de tamaño difuso de la glándula tiroides.
Impresión: Nódulos pulmonares bilaterales de naturaleza indeterminada.